Informe de TC de tórax

Descripción de hallazgos:
Voluminosa masa de adenopatías confluentes ocupando la región paratraqueal inferior y subcarinal, y se extiende al hilio derecho. Árbol tráqueo-bronquial principal permeable. Grandes vasos mediastínicos de trayecto y calibre normal. Pulmones bien insuflados, sin imágenes de condensación. Enfisema paraseptal leve que afecta los lóbulos pulmonares superiores en forma bilateral. Se demuestra multiples nódulos pulmonares: Segmento anterior del LSD, subpleural de 12 mm de diámetro. Segmento lateral de LMD, de 10 x 5 mm. Segmento basal posterior del LID de 4 mm No se observa derrame pleural. Corazón aumentado de tamaño. Ateromatosis calcica aortica.

Impresión:
Masa mediastínica compatible con adenopatías confluentes. Nódulos pulmonares bilaterales Enfisema pulmonar paraseptal de predominio de lóbulos superiores. Ateromatosis aortica.